Tomografía computada de tórax

Hallazgos:
Árbol tráqueo-bronquial principal permeable. Grandes vasos mediastínicos de trayecto y calibre normal. Aterosclerosis aórtica y coronaria. Pulmones bien insuflados, sin imágenes de condensación Nódulo de 3 mm en segmento lingular. No se observa derrame pleural. No se observa linfonodos mediastínicos aumentados de tamaño. Corazón de tamaño normal.

Impresión:
Pequeño nódulo de 3 mm en segmento lingular de naturaleza indeterminada.